Informe de TC de tórax

Hallazgos:
Árbol traqueo-bronquial principal permeable. Pulmones adecuadamente insuflados, sin imágenes de condensación ni nódulos. Tenue opacidades reticulares basales, mayor a derecha, probablemente hipoventilatorias. Superficies pleurales y pericardio sin alteraciones. Corazón de tamaño normal. Grandes vasos mediastínicos de trayecto y calibre normales. En particular, la Aorta torácica es de calibre normal, sin imágenes que sugieran trombo mural o flap de disección. No se observan linfonodos mediastínicos aumentados de tamaño.

Impresión:
Examen sin hallazgos de significado patológico.